TC DE TÓRAX

HALLAZGOS:
Árbol traqueo-bronquial principal permeable. Derrame pleural bilateral moderado provocando atelectasia de los segmentos basales de los lóbulos inferiores. Corazón de tamaño normal. Derrame pericárdico laminar. Grandes vasos mediastínicos de trayecto y calibre normales. Placas de ateromas calcificadas en el arco aórtico y origen de los vasos supra-aórticos. No se observan linfonodos mediastínicos aumentados de tamaño. Catéter venoso central con extremo distal en vena cava superior. Sonda enteral con extremo distal en cámara gástrica. Distensión del esófago, con contenido líquido. Enfisema de partes blandas de la pared del hemitórax derecho. Esqueleto torácico sin lesiones traumáticas ni infiltrativas evidentes.

IMPRESIÓN:
Moderado derrame pleural bilateral asociado a atelectasias bibasales posteriores. Ateromatosis aórtica.